Hallazgos: Tráquea y bronquios fuentes permeables y grandes vasos mediastínicos de calibre y trayecto conservado. Pulmones bien insuflados. No se observan imágenes de condensación. Existe un patrón reticular subpleural asociado a escasa panalización, sin un gradiente apico basal establecido asociado a áreas de atenuación en vidrio esmerilado. Además existen pequeños nódulos pulmonares sólidos de 5 mm, que no han variado de tamaño con respecto a control previo. No se observa derrame pleural ni neumotórax. Corazón de tamaño conservado. Pericardio sin alteraciones. Adenopatía para-aórtica izquierda y otra en ventana aorto pulmonar de 11 y 8 mm aproximadamente. No observo lesiones en ventana ósea. Placas calcificadas en pared de arco aórtico y aorta descendente.
Impresión: Enfermedad pulmonar difusa con fibrosis, con patrón no típico de UIP. Las posibilidades son UIP con patrón atipico, NSIP fibrosa, alveolitos extrínseca en etapa cronica. Nódulos pulmonares de aspecto indeterminado.